Antecedentes: Derrame pleural severo. DM-2, HTA, marcapasos.
Descripción de hallazgos: Árbol traqueo-bronquial principal permeable. Atelectasia del lóbulo inferior derecho y parcial del lóbulo medio. Pulmones sin imagen de condensación ni nódulos sospechosos. Derrame pleural derecho severo, sin signos de loculación y leve derrame pleural izquierdo. Pequeña imagen quística pulmonar de 4 mm en el lóbulo superior derecho, inespecífica. Leve derrame pericárdico. Corazón de tamaño normal. Grandes vasos mediastinicos de calibre y trayecto normales. Linfonodos retrotraqueal y paratraqueales inferiores bilaterales de hasta 11 mm de diámetro menor. Linfonodos axilares y retropectorales bilaterales de hasta 16 mm Esqueleto torácico sin lesiones traumáticas ni infiltrativas evidentes. Marcapasos en región superior izquierda del tórax, con cables continuos y electrodos en aurícula y ventrículo derechos. El bazo mide 14 mm. Imagen focal hipodensa de 10 mm en el segmento hepático II, pudiera corresponder a quiste.
Impresión diagnóstica: Derrame pleural derecho severo y leve izquierdo. Adenopatías mediastínicas, axilares y retropectorales. Esplenomegalia.